Tomografía computada de tórax

Descripción de hallazgos:
Vía aérea principal permeable. Múltiples opacidades nodulares en vidrio esmerilado bilaterales de hasta 5 mm, de distribución difusa, con predominio periférico y mayor en regiones medias y basales pulmonares. Pequeño nódulo de 3 mm en lóbulo superior derecho (imagen 66), de morfología alargada, que puede corresponder a un linfonodo intrapulmonar. No se observa imágenes de condensación. Superficies pleurales y pericardio sin alteraciones. Corazón de tamaño normal. Grandes vasos mediastínicos de trayecto y calibre normal. Escasas placas calcificadas en cayado aórtico y arteria subclavia derecha. No se observa linfonodos mediastínicos ni axilares aumentados de tamaño. Esqueleto torácico sin lesiones traumáticas ni infiltrativas evidentes. Glándula tiroides aumentada de tamaño, con algunas calcificaciones en el lóbulo izquierdo.

Impresión diagnóstica:
Múltiples nódulos subsólidos bilaterales, de naturaleza indeterminada. Se sugiere controlar. Ateromatosis aórtica y de vasos supraaórticos. Bocio .